Hallazgos:
Árbol tráqueo-bronquial principal permeable. Grandes vasos mediastínicos de trayecto y calibre normal. Aterosclerosis aórtica. Pulmones moderadamente insuflados. Nódulo calcificado de 7,8 mm en lóbulo medio. Formación quística polilobulada subpleural de 25 mm en segmento lateral del LID que parece depender de un bronquio periférico. No se observa derrame pleural. No se observa linfonodos mediastínicos aumentados de tamaño. Corazón de tamaño normal.

Impresión:
No se observan signos de diseminación secundaria en el tórax. Nódulo calcificado derecho. Formación quística basal derecha.